Informe de TC de tórax

Hallazgos:
Tubo endotraqueal con extremo distal a 47 mm de la carina. Resto del árbol tráqueo-bronquial principal permeable con algunas secreciones en bronquios fuentes principales. Condensación de segmentos superior y posteriores de ambos lóbulos inferiores mas extenso a derecha con broncograma aéreo, asociado también a foco de condensación en segmento posterior del lóbulo superior derecho. Quiste con contenido aéreo y de paredes finas en el segmento anterior del LSD, de 17 mm de diametro, asociada a banda parenquimatosa, de aspecto residual. En el segmento anterior del lóbulo superior derecho se identifica engrosamiento pleural de 30 x 9 mm asociado a una calcificación gruesa. Resto de superficies pleurales sin alteraciones. Tronco de la arteria pulmonar aumentado de calibre, mide 33 mm de diámetro. Corazón aumentado de tamaño. Pericardio sin alteraciones. Ateromatosis cálcica aortocoronaria y de troncos supraaórticos. Grandes vasos mediastínicos de trayecto y calibre normales. Adenopatía paratraqueal derecha de 15 mm en su eje corto. No se observan otros linfonodos mediastínicos aumentados de tamaño. Signos de espondilosis dorsal multisegmentaria. Fracturas costales bilaterales, algunas con callo óseo. Llama la atención la fractura del arco posterior de la novena costilla aparentemente en hueso patológico. Fracturas en cuerpo y manubrio esternal levemente desplazadas. Sonda enteral avanzada a abdomen. Hernia diafragmática posterior izquierda con contenido adiposo retroperitoneal. Signos de daño renal cronico bilateral

Impresión:
Condensaciones de segmento superior y posterior de ambos lóbulos inferiores y segmento posterior del lóbulo superior derecho que pueden estar en el contexto de neumonía por aspiración. Fracturas costales y esternales. Imagen sugerente de fractura en hueso patológico en la novena costilla izquierda. Cardiomegalia. Aumento del diametro del tronco de la arteria pulmonar que puede estar en el contexto de hipertension pulmonar. Placa calcificada pleural inespecífica Ateromatosis cálcica aorto-coronaria y de troncos supraaórtico. Hernia de Bochdaleck